TC de tórax

Descripción de hallazgos:
Árbol tráqueo-bronquial principal permeable. Escasas secreciones en tráquea y bronquio fuente derecho. Disminución de calibre del diámetro transverso de la tráquea superior hasta 8 mm, en un segmento de aproximadamente 37 mm de longitud craneocaudal, a este nivel de la pared está algo engrosada e irregular. No se observa imágenes de condensación ni nódulos sospechosos. Nódulo completamente calcificado de 5 mm en el segmento superior del lóbulo inferior izquierdo, benigno. Superficies pleurales y pericardio sin alteraciones. No se observa derrame pleural. Grandes vasos mediastínicos permeables, la aorta ascendente mide 40 mm. Algunas placas ateromatosas calcificadas aorto-coronarias. Corazón de tamaño normal. No se observan linfonodos mediastínicos aumentados de tamaño. Linfonodos calcificados hiliares izquierdos. No se observan lesiones traumáticas ni destructivas en esqueleto torácico. Leve espondilosis dorsal. Lesión ovalada hipodensa de contornos bien delimitados en la región axilar y bajo el pectoral menor izquierdo, sin alteración del tejido circundante, presenta un muy fino tabique, mide aproximadamente 47 mm.

Impresión:
Examen sin evidencia de diseminación torácica de primario conocido. Estenosis traqueal superior. Lesión hipovascular axilar izquierda, de naturaleza indeterminada, pudiera corresponder a quiste. Ateromatosis cálcica aortocoronaria.